INFORME DE TC DE TÓRAX
DESCRIPCIÓN DE HALLAZGOS: Árbol tráqueo-bronquial principal permeable, con algunas mucosidades en el extremo distal de la tráquea y el bronquio interlobar derecho. En el segmento basal anterior del lóbulo inferior derecho se identifica una opacidad nodular de bordes mal definidos, de 14 mm de diámetro máximo, con broncograma aéreo y halo en vidrio esmerilado. Adyacente a este se identifica un segundo nódulo de 10 mm de diámetro máximo, de similares características. Tenues nódulos centrolobulillares en el lóbulo medio y lóbulo inferior derecho. Pequeños nódulos subpleurales del lóbulo inferior derecha menores de 4 mm. Engrosamiento septal basal derecho. Leve derrame pleural izquierdo y laminar derecho. Nódulo sólido pleurodiafragmático izquierdo de 14 mm. Pequeñas calcificaciones bibasales. Corazón de tamaño conservado. Calcificaciones en arterias coronarias. Grandes vasos mediastínicos de trayecto y calibre normales. Adenopatía retrocrural derecha de 10 mm, con un área excéntrica de mayor densidad. No se observa otros linfonodos mediastínicos ni hiliares aumentados de tamaño. Esqueleto torácico sin lesiones traumáticas ni infiltrativas evidentes. Espondilosis dorsal multisegmentaria.
IMPRESIÓN DIAGNÓSTICA: Opacidades nodulares en lóbulo inferior derecho y nódulos centrolobulillares en lóbulo medio y LID, posiblemente de origen inflamatorio - infeccioso. Nódulo pleurodiafragmático izquierdo y adenopatía retrocrural derecha, que pueden corresponder a compromiso secundario. Leve derrame pleural izquierdo y laminar derecho.